Hallazgos:
Vía aérea principal permeable. Las opacidades pulmonares en vidrio esmerilado y numerosas densidades centrolobulillares en árbol en brote han remitido en forma significativa, persistiendo solo algunas bandas atelectásicas y escasas opacidades centrolobulillares en las bases. Discreto aumento grosor de las paredes bronquiales y bronquiectasias cilíndricas aisladas. Enfisema paraseptal y centrolobulillar distribuido predominantemente en los lóbulos superiores, sin cambios Nódulo sólido de 4 mm en el segmento apical del lóbulo superior derecho (imagen 46), sin cambios. Desaparecieron los dos pequeños nódulos cavitados. Superficies pleurales y pericardio sin lesiones. Corazón de tamaño normal Grandes vasos mediastínicos de trayecto y calibre normales. Ateromatosis aorta torácica y arteria coronaria. Disminución de tamaño de las adenopatías hiliares y mediastínicas.

Impresión:
Remisión casi completa de las imágenes de panbronquiolitis. Enfisema pulmonar. Pequeño nodulo pulmonar de naturaleza indeterminada, estable en tamaño. Ateromatosis aorto-coronario